Tomografía computada de tórax
Antecedentes clínicos: Dolor abdominal y pélvico. Episodio depresivo moderado.
Hallazgos: Vía aérea central principal permeable. No se identifican imágenes de condensación. Pequeños nódulos pulmonares, uno peribronquial en el segmento superior del lóbulo inferior derecho de 4 mm y otro de 5 mm en el segmento basal posterior del mismo lóbulo, inespecíficos. Corazón de tamaño normal. Grandes vasos mediastínicos de calibre y trayecto conservados. Superficies pleurales y pericardio sin alteraciones. No identifico adenopatías mediastínicas. Tejido tímico en mediastino anterior, de aspecto habitual. Esqueleto torácico sin lesiones destructivas ni traumáticas evidentes.
Impresión: Estudio sin hallazgos patológicos significativos. Dos pequeños nódulos pulmonares derechos incidentales, inespecíficos.